Informe de TC de tórax
Hallazgos: Aorta torácica de calibre y trayecto conservados en todos sus segmentos. No se identifican zonas de estenosis, aneurismas, hematomas, flap de disección ni engrosamientos parietales, tampoco cambios inflamatorios perivasculares. Ateromatosis aórtica calcificada y no calcificada, coronaria y en troncos supra-aórticos. Troncos supraaórticos y origen de las arterias coronarias permeables. Tronco de la arteria pulmonar de 26 mm de diámetro, permeable, así como sus ramas principales. Corazón con leve dilatación del VD. Calcificaciones en válvulas mitral y aórtica. No se identifican linfonodos aumentados de tamaño. No se observa derrame pleural ni pericárdico. Árbol traqueo-bronquial principal permeable. Leve dilatación bronquial cilíndrica a en el lóbulo inferior izquierdo. No se observa imágenes de condensación, vidrio esmerilado ni nódulos pulmonares. Esqueleto torácico sin evidencia de lesiones agresivas. Secuelas traumáticas costales anteriores izquierdas. Acuñamiento del cuerpo vertebral de 12. Nódulo tiroideo izquierdo de 10 mm de diámetro.
Impresión: Ateromatosis aórtica, coronaria y en troncos supra-aórticos. Nódulo tiroideo izquierdo. Acuñamiento de T12.